Tomografía computada de tórax

Hallazgos:
Árbol tráqueo-bronquial principal permeable. Signos de enfermdedad pulmonar difusa caracterizada por densidad reticular intralobulillar, predominantemente subpleural y en lóbulos inferiores, asociada a bronquiectasias y bronquielectasia por traccion. Escasa panalización. Tronco de la arteria pulmonar aumentada de calibre, mide 36 mm. No se observa derrame pleural. Linfonodos mediastínicos levemente aumentados de tamaño. Corazón levemente aumentado de tamaño. Calcificaciones parietales aorticas y de arterias coronarias. Nódulo calcificado en glándula tiroides.

Impresión:
Enfermedad pulmonar difusa con elementos de fibrosis, patrón compatible con UIP. Aumento del calibre de la arteria pulmonar. Ateromatosis coronaria calcificada. Nódulo tiroideo calcificado.